Informe de TC de tórax
Descripción de hallazgos: Árbol traqueo-bronquial principal permeable. Enfisema de predominio paraseptal en ambos lóbulos superiores, sin cambios. Pequeños nódulos pulmonares ya evidenciados anteriormente, los mayores de 7 mm en segmento basal lateral del LII y de 5mm en segmento anteriomedial del LII, sin cambios desde el año 2010. No se observan nódulos sospechosos. Bandas atelectásicas subsegmentarias en LM y LSI, sin cambios. Superficies pleurales y pericardio sin alteraciones. Corazón de tamaño normal. Grandes vasos mediastínicos de trayecto y calibre normales. No se observan linfonodos mediastínicos aumentados de tamaño. Esqueleto torácico sin lesiones.
Impresión: Examen sin cambios con respecto a estudio previo.